Tomografía computada de tórax

Hallazgos:
Vía aérea principal permeable. No se observa focos de condensación. Bronquiolectasias y bronquiectasias por tracción asociadas a opacidades reticulares bilaterales y tenue vidrio esmerilado, de distribución periférica y predominio en los lóbulos inferiores, con respeto subpleural bibasal. El vidrio esmerilado del examen previo ha evolucionado en su mayoría a los cambios fibróticos descritos. Se observa algunos focos de panalización en los lóbulos inferiores, especialmente en el segmento basal lateral a derecha. No se identifica nódulos pulmonares sospechosos ni derrame pleural. Grandes vasos del mediastino de calibre conservado. Corazón de tamaño normal. Calcificaciones en arterias coronarias. Linfonodos mediastínicos de tamaño normal. Hernia hiatal por deslizamiento. Esqueleto torácico sin lesiones destructivas.

Impresión:
Signos de enfermedad pulmonar difusa, con fibrosis, posiblemente en contexto de enfermedad de base. Ateromatosis coronaria.